Tomografía computada de tórax
Descripción de hallazgos: Árbol tráqueo-bronquial principal permeable. Grandes vasos mediastínicos de trayecto y calibre normal. Escasas placas calcificadas en las paredes del arco aortico. Cateter con su extremo distal en vena cava superior. Pulmones bien insuflados, sin sombras de condensación ni masas. Nódulo calcificado de 4 mm en el lobulo inferior izquierdo. Nódulo de 2 mm en el segmento superior del lobulo inferior izquierdo. Nódulo de 2 mm en el segmento superior del lóbulo superior izquierdo. Escasas imágenes de enfisema paraseptal. No se observa derrame pleural. No se observa linfonodos mediastínicos aumentados de tamaño. Corazón de tamaño normal.
Impresión: Pequeños nódulos pulmonares de naturaleza indeterminada. Nódulo pulmonar calcificado de aspecto residual. Ateromatosis calcica aortica.